HALLAZGOS:
Examen técnicamente adecuado, con buena opacificación de la arteria pulmonar y sus ramas. Se aprecia disminución en la cantidad de trombos en ambas ramas de la arteria pulmonar, con persistencia de trombos centrales y algunos parietales en ramas segmentarias bilaterales, en mayor cuantía a derecha. Tronco de la arteria pulmonar de 35 mm de diámetro. Cámaras cardiacas de tamaño conservado, con relación VD/VI < 1. Restantes grandes vasos mediastínicos sin alteraciones. No se observan linfonodos mediastínicos aumentados de tamaño. Superficies pleurales sin alteraciones. Leve derrame pericárdico, sin cambios. Árbol traqueo-bronquial principal permeable. Pulmones sin imágenes de condensación ni nódulos. Esqueleto torácico sin lesiones traumáticas ni infiltrativas evidentes.

IMPRESIÓN:
Control de tromboembolismo pulmonar, persistiendo defectos de llene en múltiples ramas segmentarias de la arteria pulmonar, sin signos de sobrecarga del VD. Persiste aumento del calibre del tronco de la arteria pulmonar, sugerente de hipertensión pulmonar. Resto sin cambios significativos.